TC de tórax

Hallazgos:
Vía aérea principal permeable. No se observa focos de condensación. Disminución de volumen del pulmón izquierdo, a expensas del lóbulo superior, que presenta algunas bandas parenquimatosas retráctiles en la región apical, con pequeñas calcificaciones, de aspecto secuelar. Nódulo sólido de 7 mm en el segmento apical de lóbulo superior derecho (imagen 41). Nódulo de 7 mm en el segmento basal posterior del lóbulo inferior derecho (imagen 101). Dos pequeños nódulos de 2 mm en el segmento apical del lóbulo superior derecho (imágenes 27 y 28). Pequeños nódulos calcificados en el segmento posterior del lóbulo superior derecho, benignos. Opacidades de aspecto atelectásico basales derechas. No se observa derrame pleural. Grandes vasos mediastínicos permeables y de calibre normal. Calcificaciones parietales aórticas y en troncos supraaórticos. Corazón de tamaño conservado. Extensas calcificaciones en plano valvular aórtico y calcificaciones coronarias. No se observa adenopatías mediastínicas. Algunos linfonodos hiliares izquierdos calcificados. Tiroides aumentada de tamaño en forma difusa, con nódulos hipodensos y algunos parcialmente calcificados. Esqueleto torácico sin lesiones destructivas.

Impresión:
Nódulos pulmonares derechos de naturaleza indeterminada, pudieran corresponder a implantes secundarios. Ateromatosis aortocoronaria. Bocio.